TC de tórax

Descripción de hallazgos:
Árbol traqueo-bronquial principal permeable. Tenue opacidad en vidrio esmerilado en el segmento anterior del lóbulo superior derecho. No se observa focos de condensación. Nódulo 4 mm en el segmento lateral del lóbulo medio (imagen 206). Granuloma calcificado en segmento ápico posterior del lóbulo superior izquierdo. Superficies pleurales y pericardio sin alteraciones. Corazón de tamaño normal. Calcificaciones en arterias coronarias. Grandes vasos mediastínicos de trayecto y calibre normales. Placas parietales calcificadas en el arco aórtico, aorta descendente y vasos supraaórticos. No se observan linfonodos mediastínicos aumentados de tamaño. Esqueleto torácico sin lesiones traumáticas ni infiltrativas evidentes. Incidentalmente, en cortes de abdomen se identifica una dilatación de la vía biliar de hasta 13 mm.

Impresión diagnóstica:
Foco parcheado en vidrio esmerilado superior derecho, puede estar en contexto inflamatorio-infeccioso. Nódulo pulmonar derecho de naturaleza indeterminada. Dilatación de la vía biliar, parcialmente caracterizable por este método. Ateromatosis aórtica y de vasos supraaórticos.